Informe de TC de tórax
Hallazgos: El árbol tráqueo bronquial principal se observa permeable. No se observa focos de condensación en el parénquima pulmonar. Corazón de tamaño normal. No observo derrame pericárdico ni derrame pleural. Aorta de calibre conservado. No observo linfonodos mediastínicos aumentados de tamaño.
Impresión diagnóstica: Examen sin hallazgos de significado patológico.